HALLAZGOS:
Árbol tráqueo-bronquial principal permeable. Grandes vasos mediastínicos de trayecto y calibre normal. Condensación basal posterior derecho de contornos bien definidos asociada a derrame pleural con engrosamiento nodular difuso de la pleura mediastínica y costal. Engrosamiento reticular asociado a bronquioloectasias en lóbulo superior izquierdo y segmento superior del LII, sugerente de fibrosis pulmonar. No se observa linfonodos mediastínicos aumentados de tamaño. Corazón aumentado de tamaño. Catéter de hemodiálisis con extremo distal en vena cava superior. Suturas metálicas de esternotomía.

IMPRESIÓN:
Condensacion basal posterior derecha asociado a engrosamiento nodular de la pleural adyacente, lo que hace plantear la posibildad de una lesion neoplasica pulmonar con metastasis pleurales.